TOMOGRAFÍA COMPUTADA DE TÓRAX
HALLAZGOS: Examen técnicamente adecuado, con buena opacificación de la arteria pulmonar y sus ramas. No se observa defectos de llene en el árbol arterial pulmonar compatibles con trombos. Tronco de la arteria pulmonar de calibre normal, mide 22 mm de diámetro. Dilatación de cavidades derechas y de la aurícula izquierda. Restantes vasos mediastínicos de trayecto y calibre normal, con algunas placas ateromatosas en el arco aórtico y el nacimiento de la arteria subclavia izquierda. No se observan linfonodos mediastínicos aumentados de tamaño. Superficies pleurales y pericardio sin alteraciones. Árbol traqueo-bronquial principal permeable. Atelectasia subsegmentarias bibasales. Sin imágenes de condensación. Dos pequeños nódulos de 3 mm en vidrio esmerilado en el segmento lateral del lóbulo medio y segmento anterior del lóbulo superior derecho (imagen 126 y imagen 178). No se observa nódulos sospechosos. Esqueleto torácico sin lesiones. Cambios postquirúrgicos de cirugía bariátrica, con hernia hiatal por deslizamiento.
IMPRESIÓN DIAGNÓSTICA: Examen sin evidencia de tromboembolismo pulmonar. Cardiomegalia. Ateromatosis aórtica. Hernia hiatal.